Informe de TC de tórax

Antecedentes clínicos:
Lesión expansiva talámica izquierda.

Hallazgos:
Vía aérea principal permeable. Pequeño traqueocele posterolateral derecho superior. No se observa focos de condensación ni nódulos pulmonares mayores de 4 mm. No se observa derrame pleural. Grandes vasos mediastínicos permeables y de calibre conservado. Corazón de tamaño normal. Stent en arteria DA. Linfonodos mediastínicos de tamaño normal. Esqueleto torácico sin lesiones destructivas.

Impresión diagnóstica:
Sin hallazgos significativos.